TC DE TÓRAX

DESCRIPCIÓN DE HALLAZGOS:
Árbol traqueo-bronquial principal permeable, con leve engrosamiento parietal bronquial difuso. No se observan imágenes de condensación. Nódulo alargado de 11 mm en el lóbulo medio (imagen 175), sin cambios. Enfisema paraseptal substancial con bulas de hasta 27 mm y centrolobulillar moderado, de similar extensión y distribución con respecto al previo. Superficies pleurales sin alteraciones. Corazón de tamaño normal, sin derrame pericárdico. Grandes vasos mediastínicos de trayecto y calibre normales. Ateromatosis aórtica y de vasos supraaórticos. No se observan linfonodos mediastínicos ni axilares aumentados de tamaño. Nódulo ovalado denso de 9 mm mamario derecho, de similar tamaño. Esqueleto torácico sin lesiones de aspecto agresivo.

IMPRESIÓN:
Enfisema pulmonar estable. Ateromatosis aórtica y supraaórtica.